TC de tórax

Descripción de hallazgos:
Árbol traqueobronquial principal permeable. Atelectasias basales bilaterales que compromete los lóbulos inferiores y del lóbulo medio. Se la ha agregado un foco de vidrio esmerilado de morfología triangular en el segmento basal anterior del lóbulo inferior derecho. Esta zona se corresponde con una imagen de hipodensidad en la arteria para este segmento que impresionan corresponder a un trombo. En el resto del territorio vascular pulmonar no se observan defectos de llene. No se observan nódulos sospechosos. Superficies pleurales y pericardio sin alteraciones. Corazón aumentado de tamaño. Aumento de calibre y arteria pulmonar, mide 31 mm. Aorta de calibre normal con placas de ateroma parietales. Calcificaciones en las arterias coronarias. Linfonodos hiliares o mediastínicos levemente aumentados de tamaño. Esqueleto torácico sin lesiones traumáticas ni infiltrativas.

Impresión diagnóstica:
Tenue defecto de llene subsegmentario basal derecho compatible con tromboembolismo pulmonar. Pequeño foco de vidrio esmerilado basal que puede corresponder a hemorragia o infarto. Atelectasias basales bilaterales.